Informe de TC de tórax
Descripción de hallazgos: Aorta torácica de calibre y trayecto conservados en todos sus segmentos. La aorta ascendente mide 31 mm y la descendente 22 mm, con algunas placas de ateroma hipodensas parcialmente calcificadas marginales. Tronco de la arteria pulmonar de calibre normal, mide 26 mm de diámetro. Leve dilatación de las arterias bronquiales en forma bilateral, alcanzando un diámetro máximo de 3 mm a derecha. Corazón de tamaño normal. Pericardio sin alteraciones. Superficies pleurales lisas, no se observa derrame. Linfonodos mediastínicos de tamaño normal. Tubo de traqueostomía a 39 mm de la carina. Árbol traqueo-bronquial principal permeable. Persisten las áreas con patrón en mosaico, asociadas a engrosamiento bronquial y bronquiectasias cilíndricas especialmente en ambas bases y lóbulo medio, donde también hay impactación mucosa. Atelectasia subsegmentaria bibasales, de predominio a derecha. No se observan imágenes de condensación ni nódulos sospechosos. Fracturas antiguas de arcos costales posteriores derechos, sin cambios.
Impresión: Leve dilatación de las arterias bronquiales. Enfermedad de la vía aérea. Ateromatosis aórtica.